Tomografía computada de tórax
Hallazgos: Árbol tráqueo-bronquial principal permeable. Placas calcificadas en las paredes aorticas. Dilatación del tronco de la arteria pulmonar. Aumento de tamaño de cámaras cardíacas izquierdas. Imagen sugerente de pequeña comunicación interauricular. Pulmones bien insuflados, sin sombras de condensación ni nódulos. Escasas densidades reticulares periféricas en ambos pulmones. No se observa derrame pleural. No se observa linfonodos mediastínicos aumentados de tamaño. Fracturas costales antiguas bilaterales.
Impresión: Signos sugerentes de hipertension pulmonar. Pequeña comunicación interauricular.